TC de tórax

Descripción de hallazgos:
Árbol tráqueo bronquial principal permeable. No se observa imágenes de condensación. Bronquiectasias y bronquiolectasias en segmento anterior y segmento lingular del lóbulo superior izquierdo, asociado a disminución de volumen de dichos con algunas impactaciones mucosas. También se observan pequeñas bronquiolectasias en el segmento medial del lóbulo medio asociado a fenómenos atelectásicos. Bronquiectasias y bronquiolectasias cilíndricas en lóbulo superior derecho, asociado a pequeñas bandas atelectásicas. Se observa un nódulo subpleural de 7 mm. en el segmento lateral del lóbulo medio (imagen 192 serie 1) sin cambios. Nódulo de 5 mm. adyacente a la cisura menor (imagen 146 serie 1) sin cambios. Se observa una opacidad nodular en el lóbulo medio (imagen 188 serie 1) de 4 mm,de naturaleza indeterminada. En el segmento basal anterior del lóbulo inferior derecho se observa un nódulo de 3 mm. (imagen 212 serie 1), sin cambios con respecto a examen previo. Se observa un nódulo en vidrio esmerilado en el segmento superior del lóbulo inferior izquierdo (imagen 145 serie 1), de 7 mm., sin cambios con respecto a examen previo. Superficies pleurales y pericardio sin alteraciones. Corazón de tamaño normal. Grandes vasos mediastínicos de trayecto y calibre conservados. Placas de ateroma calcificadas parietales aórticas. Posible malformación vascular pulmonar de 10 mm. en el lóbulo superior izquierdo, sin cambios. No se observa linfonodos mediastínicos aumentados de tamaño. Linfonodos subcarinales calcificados, sin cambios. Pectus excavatum. Esqueleto torácico sin lesiones traumáticas ni infiltrativas evidentes. Espondilosis dorsal.

Impresión diagnóstica:
Nódulos pulmonares bilaterales de aspecto indeterminado, sin cambios. Bronquiolectasias y fenómenos atelectásicos en ambos lóbulos superiores y lóbulo medio, sin cambios. Pectus excavatum.